TC de tórax

Descripción de hallazgos:
Examen técnicamente adecuado, con buena opacificación de la arteria pulmonar y sus ramas. Defecto de llene que compromete la arteria pulmonar para el lóbulo inferior derecho y sus ramas distales subsegmentarias, compatible con trombosis reciente, que se asocia a atelectasia de los segmentos basales del LID. No se observan signos de sobrecarga derecha, con un tronco de la arteria pulmonar que mide 24 mm y una relación VD/VI menor a 1. Resto de los grandes vasos mediastínicos son de trayecto y calibre normal. Ateromatosis calcificada del cayado y aorta descendente. No se observan linfonodos mediastínicos aumentados de tamaño. Corazón de tamaño normal. No se observa derrame pericardico. Parénquima pulmonar sin imágenes de condensación ni nódulos mayores de 5 mm. Atelectasia subsegmentaria lingular izquierda. Mínimo derrame pleural derecho. Múltiples fracturas costales antiguas izquierdas.

Impresión:
Signos de tromboembolismo pulmonar agudo que compromete la arteria para el lóbulo inferior derecho y sus ramas subsegmentarias distales, sin signos de sobrecarga cardiaca derecha. Atelectasia de los segmentos basales del LID y subsegmentaria lingular izquierda. Ateromatosis calcificada de cayado y aorta descendente. Mínimo derrame pleural derecho. Múltiples fracturas costales antiguas izquierdas.